TC de tórax
Hallazgos: Árbol traqueo-bronquial principal permeable. Masa peribroncovascular en el segmento anterior del LSI, de 30 mm de eje mayor, rodeada de un halo en vidrio esmerilado, que determina amputación del bronquio subsegmentario asociada a opacidades satélite de relleno alveolar peribroncovasculares, en el mismo segmento y en el semento superior del LII. Pequeños nódulos pulmonares bilaterales menores de 4 mm y pequeña opacidad de nodular subpleural de 7 mm en el segmento anterior del lóbulo superior izquierdo (imagen 70). Mínimo enfisema paraseptal en lóbulos superiores. Superficies pleurales y pericardio sin alteraciones. Corazón de tamaño normal. Grandes vasos mediastínicos de trayecto y calibre normales. Adenopatías mediastínicas e hiliares bilaterales, las de mayor tamaño, subcarinal de 20 mm y paratraqueal superior derecha de 23 mm. Adenopatías supraclaviculares bilaterales, de predominio izquierdo, de hasta 18 mm. Cambios degenerativos en columna dorsal baja, sin lesiones destructivas evidentes.
Impresión: Masa del LSI, asociada a adenopatías mediastínicas, hiliares y supraclaviculares bilaterales, que puede ser de origen inflamatorio - granulomatoso o desorden linfoproliferativo. Pequeños nódulos pulmonares bilaterales de naturaleza indeterminada. Mínimo enfisema pulmonar.